TC de tórax
Hallazgos: Se logra adecuada opacificación de la arteria pulmonar y sus ramas segmentarias, con limitada evaluación de ramas subsegmentarias. No se observan defectos de llene en el árbol arterial pulmonar compatibles con trombos. Tronco de la arteria pulmonar de 23 mm de diámetro, normal. Cámaras cardiacas de tamaño conservado, con relación VD/VI < 1. Grandes vasos mediastínicos sin alteraciones. No se observa adenopatías mediastínicas. Superficies pleurales y pericardio sin alteraciones. No se evidencia derrame pleural. Árbol traqueo-bronquial principal permeable. Atelectasias subsegmentarias bibasales. No se aprecian imágenes de condensación ni nódulos sospechosos mayores a 3 mm. Esqueleto torácico sin lesiones traumáticas ni infiltrativas evidentes.
Impresión diagnóstica: Examen sin evidencias de tromboembolismo pulmonar hasta ramas segmentarias. Atelectasias subsegmentarias bibasales